Informe de TC de tórax
Descripción de hallazgos: Árbol traqueo que el principal permeable. Tubo traqueal con su extremo distal a 40 mm de la carina. Pulmones hipoinsuflados. Focos de relleno alveolar y atelectasia que comprometen los segmentos posterior del lóbulo superior derecho y superior y basal posterior del lóbulo inferior derecho. Focos de relleno alveolar y atelectasia del lóbulo inferior izquierdo y en la língula. Algunas opacidades en vidrio esmerilado perihiliares bilaterales, de aspecto congestivo. Derrame pleural laminar bilateral. Tubos pleurales y mediastínico subxifoideos bien situados. Escaso neumotórax bilateral, mínimo neumomediastino anterior. Moderado derrame pericárdico, con componente hemático. Electrodos epicárdicos. Corazón aumentado de tamaño, con adelgazamiento de la pared lateral apical del VI. Prótesis valvular mitral. Grandes vasos mediastínicos de trayecto y calibre normal, con algunas placas ateromatosas aórticas y de troncos supraaórticos, clips quirúrgicos adyacentes a la aorta ascendente. En la vena braquiocefálica izquierda se observan algunas imágenes hipodensas que pueden corresponder a artefacto por flujo o a pequeños trombos. Calcificaciones coronarias y cambios post cirugía de revascularización miocárdica. Dos catéteres yugulares derechos con extremo distal en vena cava superior y aurícula derecha. No se identifica adenopatías mediastínicas ni hiliares. El estudio de ventana ósea no muestra lesiones destructivas, alambres de esternotomía reciente sin alteraciones. Leve enfisema de partes blandas de pared torácica anterior izquierda.
Impresión diagnóstica: Hallazgos compatibles con neumonía multifocal. Cambios postquirúrgicos cardíacos y mediastínicos. Adelgazamiento de la pared lateral del VI, en contexto de pseudoaneurisma roto reparado. Mínimo neumotórax y neumomediastino y derrame pleural laminar bilateral. Moderado hemopericardio, probablemente en contexto postquirúrgico.